DESCRIPCIÓN DE HALLAZGOS:
Árbol traqueo-bronquial principal permeable. No se observan imágenes de condensación. Pequeña bula apical derecho Pequeño granuloma calcificado en el lóbulo superior izquierdo. No se observan nódulos sospechosos. Nódulo tiroideo parcialmente calcificado de 9 mm en el lóbulo izquierdo. Nódulo tiroídeo calcificado en el tercio inferior del lóbulo derecho. Superficies pleurales y pericardio sin alteraciones. Corazón de tamaño normal. Grandes vasos mediastínicos de trayecto y calibre normales. Ateromatosis aórtica y coronaria leve. No se observan linfonodos mediastínicos aumentados de tamaño. Esqueleto torácico sin lesiones traumáticas ni infiltrativas evidentes. Cambios degenerativos discales dorsales.

IMPRESIÓN DIAGNÓSTICA:
Nódulos tiroídeos parcialmente calcificados. Ateromatosis aortocoronaria.